Tomografía computada de tórax
Hallazgos: Árbol tráqueo-bronquial principal permeable. Pulmones bien insuflados. Nódulos pulmonares, el mayor paracisural de 6 mm en el segmento superior del LID, todos sin cambios respecto a examen previo. Pequeñas opacidades en vidrio esmerilado a nivel del segmento anterior del LSI y basal lateral del LID, junto con otras de aspecto nodular de 7 mm en este mismo segmento y de 4 mm subpleural en el segmento superior del LID, no visibles en examen previo. Superficies pleurales y pericardio sin alteraciones. Corazón de tamaño normal. Grandes vasos mediastínicos de trayecto y calibre normales. Ateromatosis cálcica aórtica. Reservorio de quimioterapia en región pectoral izquierda, con catéter subclavio izquierdo con su extremo en vena cava superior. No se observan linfonodos mediastínicos aumentados de tamaño. Elementos de osteosíntesis a nivel del cuerpo vertebral de C6
Impresión: Control de cáncer de colon. Nódulos pulmonares estables respecto a examen previo. Pequeñas opacidades pulmonares en vidrio esmerilado y otras de aspecto nodular no visualizadas en control previo, pueden representar focos inflamatorios, o reaccion a drogas. Ateromatosis cálcica aórtica.